Tomografía computada de tórax
Hallazgos: Vía aérea central permeable. No se observan imágenes de condensación. Múltiples nódulos pulmonares sólidos bilaterales de diversos tamaños, distribuidos al azar, el de mayor tamaño mide 26 x 23 mm, ubicado en el segmento basal posterior del lóbulo inferior derecho. No se observa derrame pleural. Grandes vasos mediastínicos de trayecto y calibre normales. Ateromatosis cálcica aórtica y subclavia izquierda. Corazón de tamaño normal. Leve cantidad de líquido pericárdico. Linfonodos supraclaviculares izquierdos, prevasculares y retrocrurales derechos aumentados de tamaño hasta 20 mm en la región cervical inferior izquierda, con centro hipodenso, posiblemente por necrosis. Reservorio en pared torácica anterior izquierda con catéter con extremo en vena innominada.
Impresión: Nódulos pulmonares bilaterales compatibles con implantes secundarios. Adenopatías mediastínicas y supraclaviculares. Ateromatosis cálcica aórtica y de arteria subclavia izquierda.